Descripción de hallazgos:
Vía aérea permeable. Corazón de configuración normal. No se observa derrame pericárdico. No se identifican adenopatías hiliares ni mediastínicas. Áreas parchadas de opacidad en vidrio esmerilado, bilaterales, de predominio periféricas, con relleno alveolar peribronquiolar en ambos pulmones, predominantemente en bases pulmonares. No se observa derrame pleural ni neumotórax.

Impresión diagnóstica:
Compromiso parenquimatoso pulmonar bilateral multifocal compatible con neumopatía COVID19.